TOMOGRAFÍA COMPUTADA DE TÓRAX
HALLAZGOS: Árbol tráqueo-bronquial principal permeable. Traqueocele postero-lateral derecho de 14mm. Pulmones bien insuflados, sin imágenes de condensación. Imágenes de aspecto cicatricial en ambos vértices Numerosos nódulos pulmonares sólidos menores a 4mm, algunos de morfología triangular que pudiesen corresponder a linfonodos y otros de naturaleza indeterminada. No se observa derrame pleural. No se observa linfonodos mediastínicos aumentados de tamaño. Grandes vasos mediastínicos de trayecto y calibre normal. Corazón de tamaño normal. Caudal al ángulo inferior de la escápula se observa lesión ovalada de 30 mm de diámetro mayor, de bordes lobulados bien definidos, con densidad ósea y zonas de menor atenuación en su porción central, sin cambios respecto a examen previo. Reflujo del medio de contraste.
IMPRESIÓN DIAGNÓSTICA: Cicatrices en ambos vértices pulmonares. Numerosos nódulos pulmonares bilaterales, algunos corresponden a linfonodos y otros de naturaleza indeterminada. Miositis osificante vs condroma dorsal izquierda en control.